Tomografía computada de tórax

Descripción de hallazgos:
Árbol tráqueo-bronquial principal permeable. Grandes vasos mediastínicos de trayecto normal. Como variante anatómica, la arteria carótida común izquierda se origina en el tronco arterial braquiocefálico. Placas de ateroma calcificadas en la aorta. Pulmones bien insuflados, sin focos de condensación. Múltiples nódulos pulmonares calcificados, sin variación. Finas bandas atelectásicas en lóbulo medio y ambos lóbulos inferiores. No se observa derrame pleural ni neumotórax. No se observa linfonodos mediastínicos aumentados de tamaño. Linfonodo calcificado de 5 mm hiliar derecho. Corazón de tamaño normal. Reservorio de quimioterapia con catéter con extremo distal en tronco venoso braquiocefálico.

Impresión diagnóstica:
Nódulos pulmonares calcificados. Ateromatosis cálcica aortica.